TC de tórax

Hallazgos:
Examen técnicamente adecuado, con buena opacificación de la arteria pulmonar y sus ramas. No se observan defectos de llene en el árbol arterial pulmonar compatibles con trombos. Tronco de la arteria pulmonar de 31 mm de diámetro. El resto de los grandes vasos mediastínicos no presenta alteraciones. Cardiomegalia a expensas del crecimiento auricular izquierdo, con relación VD/VI < 1. Prótesis valvular mitral. No se observan linfonodos mediastínicos aumentado de tamaño. No se identifica derrame pleural ni pericárdico. Árbol traqueo-bronquial principal permeable. No se observan imágenes de condens4ción ni nódulos sospechosos. Bandas atelectásicas en ambos lóbulos inferiores. Discreto vidrio esmerilado y retículo subpleural en porción declive de ambos lóbulos inferiores, posiblemente por hipoinsuflación. Esqueleto torácico sin lesiones traumáticas ni infiltrativas. Suturas esternales sin alteraciones.

Impresión:
Examen sin evidencia de tromboembolismo pulmonar. Mínima dilatación del tronco de la arteria pulmonar Crecimiento auricular izquierdo. Bandas atelectásicas en ambos lóbulos inferiores.